TOMOGRAFÍA COMPUTADA DE TÓRAX

ANTECEDENTES:
Observación tromboembolismo pulmonar. Infección por covid 19.

HALLAZGOS:
Adecuada opacificación de arteria pulmonar y sus ramas principales, no identificando defectos de llene sugerentes de trombos. Corazón de tamaño normal, con adecuada relación a las cámaras ventriculares. Grandes vasos mediastínicos de calibre y trayecto conservados. Tronco de la arteria pulmonar mide 28 mm. Árbol traqueobronquial principal permeable. Focos de condensación bilaterales y distribución periférica en todos los lóbulos pulmonares de predominio hacia el aspecto posterior de los lóbulos inferiores, donde algunas muestran cierto respeto subpleural. Pericardio fino, sin derrame. No se observa derrame pleural. Linfonodos mediastínicos de tamaño normal. Esqueleto torácico sin lesiones agresivas.

IMPRESIÓN:
Estudio sin evidencia de tromboembolismo pulmonar. Neumonía multifocal, con patrón altamente sugerente de covid 19.